Informe de TC de tórax

Hallazgos:
Árbol traqueo-bronquial principal permeable. En el aspecto postero lateral derecho de la tráquea se identifica una imagen aérea polilobulada de hasta 10 mm, sin clara comunicación con la tráquea y sin cambios inflamatorios. No se observan imágenes de condensación. Pequeñas atelectasias subsegmentarias lineales bibasales. Nódulo en vidrio esmerilado de 4 mm en el segmento apicoposterior del lóbulo superior izquierdo (imagen 107). Superficies pleurales y pericardio sin alteraciones. Corazón de tamaño normal. Grandes vasos mediastínicos de trayecto y calibre normales. No se observan linfonodos mediastínicos aumentados de tamaño. Esqueleto torácico sin lesiones traumáticas ni infiltrativas. Cambios degenerativos de columna dorsal. Pequeña hernia hiatal por deslizamiento.

Impresión:
Imagen aérea paratraqueal derecha compatible con divertículo traqueal. Pequeña hernia hiatal.